Descripción de hallazgos:
Vía aérea central permeable. No se observan focos de condensación. Persisten los cinco nódulos sólidos en el segmento posterior del lóbulo superior derecho de 5 mm (imagen 90), en el segmento superior del lóbulo inferior izquierdo de 9,5 mm (imagen 134), en el segmento superior de la língula de 18,6 mm (imagen 142), en el segmento medial del lóbulo inferior derecho de 6,8 mm (imagen 162) y en el segmento medial del lóbulo medio de 11 mm (imagen 178), todos sin cambios respecto estudio previo. Nódulo subsólido de 3,5 mm en el segmento apical del lóbulo superior derecho (imagen 76) y pequeña opacidad en vidrio esmerilado periférica en el segmento anterior del lóbulo superior izquierdo de 5 mm (imagen 109), ambos sin cambios. No han aparecido nuevos nódulos. Superficies pleurales sin alteraciones. Corazón de tamaño normal. No se observa derrame pericárdico. Grandes vasos mediastínicos de trayecto y calibre normales. Pequeña placa de ateroma cálcicas en arco aórtico. No se observan adenopatías mediastínicas, hiliares ni axilares. Reservorio de quimioterapia en el espesor del tejido celular subcutáneo de la región pectoral derecha con extremo distal en tronco braquiocefálico derecho. Tiroides de tamaño normal, con pequeñas imágenes hipodensas de hasta 3 mm en ambos lóbulos. No se observa lesiones óseas infiltrativas.

Impresión:
Nódulos pulmonares metastásicos bilaterales estables. Pequeños nódulos tiroideos. Ateromatosis aórtica.